Tomografía computada de tórax

Hallazgos:
Árbol traqueo-bronquial principal permeable, con escasas secreciones traqueo-bronquiales. Nódulos pulmonares bilaterales. LSD segmento anterior se observa nódulo de 13 mm que comprime bronquio segmentario adyacente (imagen 187), en segmento superior otro de 4mm en (imagen 145), en LM uno de 3mm (imagen 246), En LID en segmento superior uno de 3mm (imagen 157), y en otro en segmento basal anterior, de contornos lobulados de 6 mm (imagen 291). En LSI segmento anterior hay un nódulo de 5mm con calcificación central (imagen 179). En LII segmento basal anteromedial se observan imágenes adyacentes a la pleura de 13 y 9 mm (imagen 293), se observa otro nódulo de 3mm en el mismo segmento (imagen 305). Enfisema de predominio centrolobulillar mayormente en lóbulos superiores. No se observa derrame pleural, ni pericárdico. Corazón con prominencia de las cavidades derechas. Grandes vasos mediastínicos de trayecto y calibre normales. Arteria subclavia derecha aberrante como variante. No se observan adenopatías hiliares o mediastínicas. Fracturas costales izquierdas con signos de consolidación en evolución.

Impresión:
Nódulos pulmonares de distribución aleatoria, con aspecto de implantes secundarios, especialmente los de mayor tamaño. Enfisema pulmonar. Fracturas costales izquierdas.